Hallazgos: En la rama basal posterior del lóbulo inferior derecho hay un pequeño defecto central compatible con tromboembolismo. El tronco de la arteria pulmonar de calibre normal. No hay dilatación de ventrículo derecho. Las adenopatías de la región axilar izquierda han disminuido significativamente de tamaño, de modo que actualmente corresponde a linfonodos de tamaño normal. No observo ganglios aumentados de tamaño en el mediastino ni en los hilios pulmonares. Pulmones poco insuflados, sin imágenes de consolidación, pequeños focos de relleno alveolar peribronquiales en los lóbulos inferiores y lóbulo superior derecho. Corazón y vasos del mediastino de calibre y trayecto normal. Pequeñas calcificaciones de las arterias coronarias.
Impresión: Significativa disminución de tamaño de los ganglios a nivel axilar bilateral, sin demostrarse adenopatías actuales. Pequeño tromboembolismo subsegmentario del lóbulo inferior derecho que no era evidente en estudio previo disponible (tomografía computada de noviembre 2013). Ateromatosis aorto coronaria. Pequeños focos de relleno alveolar peribronquiales en las bases pulmonares, inespecíficos.